Hallazgos:
Moderado a severo enfisema pulmonar centro lobulillar en los lóbulos superiores. Nódulo de 7 mm. con calcificación central en el segmento posterior del lóbulo superior derecho. Pequeños nódulos calcificados en el segmento apical del lóbulo superior derecho. Nódulo de 7 mm. en el segmento superior del lóbulo inferior izquierdo con aspecto de un foco de impactación mucosa. Opacidad nodular visible en la radiografía corresponde a foco de esclerosis moderada en los cuerpos vertebrales T11 y T12 secundario a una discopatía a este nivel. Grandes vasos de calibre conservado. Placas de calcio en la aorta. Corazón de tamaño normal. Calcificaciones en el anillo de la válvula mitral. Linfonodos mediastínicos de tamaño normal.

Impresión:
Moderado a severo enfisema pulmonar. Nódulos pulmonares derechos benignos. La opacidad nodular visible en la radiografía corresponde a cambios escleróticos en cuerpos vertebrales secundarios a discopatía. Arterioesclerosis aórtica.